INFORME DE TC DE TÓRAX
ANTECEDENTES CLÍNICOS: Contusión pulmonar.
HALLAZGOS: Tráquea y bronquios permeables. Leve derrame pleural derecho levemente aumentado de densidad sin alcanzar el rango hemático (hasta 26 UH). Condensación en los segmentos basales del lóbulo inferior a este mismo lado. Bandas atelectásicas en la base izquierda. No se observa neumotórax. Aorta torácica y arteria pulmonar de calibre conservado. Placas de ateroma en la pared aórtica y arterias coronarias. Corazón aumentado de tamaño a expensas principalmente de las cavidades izquierdas. Linfonodos hiliares y mediastínicos de tamaño normal. Fractura desde la séptima a la décima costilla en el aspecto lateral. El fragmento posterior de la octava costilla se desplazó hacia medial, intratorácica. La novena y décima tienen fractura en dos partes. Suturas metálicas esternales. Leve aumento de partes blandas en relación a los sitios de fractura. Hígado de morfología normal. Vía biliar y vesícula sin alteraciones. No se observa líquido libre intra-abdominal. Nódulo cutáneo anterior.
IMPRESIÓN: Fracturas costales derechas, la octava con desplazamiento intratorácico. Leve derrame pleural derecho. Condensación del lóbulo inferior derecho que debe corresponder a atelectasia y contusión pulmonar. Cardiomegalia. Aterosclerosis aórtica y coronaria.